Tomografía computada de tórax

Hallazgos:
Arbol traqueobronquial permeable. Grandes vasos mediastínicos de calibre y trayecto conservado. El nódulo pulmonar sólido del segmento medial del lóbulo medio de 3 mm (imagen 86) y el del segmento apical del LSD de 3 mm (imagen 35) sin cambios. Han desaparecido las opacidades tenues del lobulo inferior derecho y segmento superior del LII, confirmando su naturaleza inflamatoria. Disminución del tamaño de las adenopatías retrocrurales derechas, actualmente de 11 mm (19 mm en examen previo). Algunos linfonodos paraaórticos izquierdos que alcanzan 9.1 mm, con centro necrótico, sin cambios significativos. Corazón de tamaño normal. No se observan lesiones torácicas traumáticas o destructivas.

Impresión diagnóstica:
Control de nódulos pulmonares estables en tamaño. Desaparicion de las opacidades del LID y segmento superior del LII de aspecto inflamatorio. Disminución de tamaño de adenopatía retrocrural derecha. Linfonodos paraaórticos izquierdo, sin cambios significativos.